TC de tórax

Hallazgos:
Vía aérea principal permeable. No se observa focos de condensación ni nódulos pulmonares. Bandas atelectásicas en el lóbulo inferior derecho. No se observa derrame pleural. Superficie pleural sin alteraciones. No se observa neumotórax. Persiste tejido con densidad partes blandas mediastínico anterior, que se extiende desde nivel de la vena braquiocefálica izquierda hacia caudal hasta el tejido adiposo epipericárdico derecho, de similar tamaño que en examen previo, su espesor máximo es de 29 mm en el plano axial, a nivel del tronco pulmonar. Contacta la vena cava superior, parte de la aorta ascendente y del arco aórtico y el pericardio de las cámaras derechas. Las adenopatías mediastínicas asociadas han disminuido de tamaño, sólo persisten algunos linfonodos paraaórticos aumentados de tamaño de hasta 12 mm, que antes se encontraban continuidad con la masa. No se observa adenopatías hiliares ni axilares. Grandes vasos mediastínicos permeables. Menor calibre de la vena yugular interna izquierda. Corazón de tamaño normal, no se observa derrame pericárdico. Leve aumento de tamaño difuso de la glándula tiroides. Esqueleto torácico sin lesiones destructivas.

Impresión:
Tejido con densidad partes blandas mediastínico anterior, estable en tamaño. Disminución de las adenopatías mediastínicas y resolución del derrame pleural bilateral.